Hallazgos:
Vía aérea central permeable. No observo focos de condensación ni nódulos sospechosos. Leve a moderado derrame pericárdico, con un espesor máximo de 12 mm Leve derrame pleural izquierdo y laminar derecho. Se asocian opacidades parenquimatosas en banda de aspecto atelectásico y discreto engrosamiento liso de los septos adyacentes. En este estudio no contrastado no identifico engrosamientos evidentes de las hojas pleurales. Corazón de tamaño normal. Aorta torácica y tronco de la arteria pulmonar de calibre conservado. No identifico adenopatías mediastínicas. Esqueleto torácico sin lesiones agresivas evidentes.

Impresión:
Leve derrame pleural bilateral y moderado derrame pericárdico.